TC de tórax
Hallazgos: Árbol tráqueo-bronquial principal permeable. Pulmones disminuidos de tamaño, con enfermedad pulmonar difusa caracterizada patrón reticular intralobulillar de predominio subpleural asociado a bronquiectasias y bronquiolectasias por tracción y en menor grado áreas de atenuación en vidrio esmerilado. Escasa panalizacion. Densidad de partes blandas en unión de cisuras mayor y menor. Imágenes quísticas aéreas de hasta 12 mm en lóbulo inferior izquierdo. Grandes vasos mediastínicos de calibre normal. Calcificaciones parietales aorticas y en recorrido de arteria coronaria izquierda. No se observa derrame pleural. Linfonodos mediastínicos discretamente aumentados de tamaño. Corazón de tamaño normal.
Impresión: Enfermedad pulmonar difusa con elementos de fibrosis avanzada, con patron no tipico de UIP. Densidad de partes blandas en unión de cisuras mayor y menor, no pudiendo establecer origen pulmonar o extrapleural. Ateromatosis calcificada de aorta y arteria coronaria izquierda.